INFORME DE TC DE TÓRAX

HALLAZGOS:
Tronco arterial pulmonar de calibre normal, sin trombos en sus ramas principales. Aorta torácica permeable y de calibre normal, no se observa flap de disección ni hematoma intramural, presenta algunas placas de ateroma calcificadas en la porción descendente. Troncos supraaórticos permeables y de calibre normal. En particular, los vasos subclavios derechos están permeables y de calibre conservado en reposo y con maniobras dinámicas. Corazón con dilatación de las aurículas. Leve cantidad líquido pericárdico. Imagen ovalada con densidad líquida paracardíaca izquierda de 22 x 10 mm, márgenes bien definidos, sin alteración del tejido circundante. No se observaron adenopatías. Pequeño nódulo hipodenso tiroideo derecho. No se observa derrame pleural. Leve aumento de tamaño de los linfonodos axilares derechos hasta 14 mm. No se observa adenopatías mediastínicas. Vía aérea principal permeable. Leve dilatación bronquial cilíndrica bibasal. No se observa focos de condensación ni nódulos de carácter sospechoso. Trazas de enfisema centrolobulillar. Nódulo subpleural de 9 mm basal posterior derecho, con aspecto de linfonodo intrapulmonar. Sin lesiones óseas de carácter destructivo. Nódulo renal izquierdo de 23 mm hiperdenso espontáneamente, que no realza, compatible con quiste con contenido. Otra lesión de similares características más pequeña en el riñón derecho. Leve dilatación de la vía biliar intra y extrahepática, mide hasta 8 mm en el colédoco.

IMPRESIÓN:
Leve dilatación bronquial bibasal. Leve derrame pericárdico. Imagen quística paracardíaca izquierda, que puede corresponder a un receso pericárdico o un quiste pericárdico. Dilatación biauricular. Pequeño nódulo tiroideo derecho. Adenopatías axilares derechas.